Tomografía computada de tórax

Hallazgos:
Dilatación fusiforme y asimétrica de aorta torácica ascendente tubular, comprometiendo principalmente la pared lateral derecha. Mide hasta 46,8 mm de diámetro. No se observa flap de disección ni áreas de estenosis. Coartación aórtica tratada con stent de aorta descendente desde el istmo hacia distal con calibre de 15 mm y una extensión de 53mm. Sin estenosis residual focal. No se observan vasos colaterales. Medidas de la aorta: Segmento Medida (mm) Anillo valvular aórtico 20 x 23 Porción sinusal 34 Unión sino-tubular 34 Aorta ascendente proximal 46,8 x 42 Aorta ascendente distal 26 Arco aórtico transverso 22 Arco aórtico distal 16 Istmo 15 Aorta descendente 16 Aorta infradiafragmática 15 Aorta a la altura del tronco celíaco 14 Aorta a la altura de la arteria mesentérica superior 13 Aorta a la altura de las arterias renales 12 Válvula aórtica bicúspide por fusión entre velos coronarios, con rafe completo, sin calcificaciones. Tronco de la arteria pulmonar de 18mm de diámetro. Corazón de tamaño normal. Linfonodos mediastínicos de tamaño normal. No se observa derrame pleural ni pericárdico. Árbol traqueo-bronquial principal permeable. Pulmones adecuadamente insuflados, sin imágenes de condensación. Nódulo en vidrio esmerilado en el segmento basal lateral del lóbulo inferior izquierdo. Esqueleto torácico sin lesiones relevantes.

Impresión:
Dilatación aneurismática asimétrica de aorta ascendente asociado a válvula aórtica bicúspide. Coartación aórtica tratada con stent, sin evidencia de estenosis residual o colaterales. Nódulo en vidrio esmerilado en el lóbulo inferior izquierdo, de naturaleza indeterminada. Se sugiere controlar.